Tomografía computada de tórax

Hallazgos:
Tráquea y bronquios principales permeables. Pulmones sin focos de condensación ni nódulos sospechosos Pequeños nódulos subpleurales poligonales y en relación a las cisuras, menores de 3 mm con aspecto de linfonodos intrapulmonares (imágenes 57,65 y 145). Mínimo derrame pleural a derecha. A izquierda no se observa derrame pleural. Grandes vasos del mediastino de calibre y trayecto conservados. Placas calcificadas en el arco aórtico y aorta descendente. Corazón de tamaño normal. Ateromatosis coronaria. No se identifica adenopatías hiliares, mediastínicas ni axilares. Pequeños linfonodos epipericárdicos menores de 4 mm. Esqueleto torácico sin lesiones destructivas evidentes. Fracturas de arcos costales derechos, consolidadas. Varices periesofágicas. En los segmentos abdominales visibles se identifican signos de daño hepático crónico, con un área periférica exofítica en el segmento V- VII que puede corresponder a la lesión neoplásica ya conocida. Esplenomegalia y ascitis.

Impresión diagnóstica:
Estudio torácico sin evidencia de diseminación secundaria de primario conocido. Mínimo derrame pleural derecho. Ateromatosis aórtica, coronaria y de vasos supraaórticos.